TC de tórax
Antecedentes: Tumor maligno del colon, etapificación. No se cuenta con exámenes previos.
Hallazgos: Vía aérea principal permeable. Leve engrosamiento de las paredes bronquiales. No se observa focos de condensación ni nódulos pulmonares de carácter sospechoso. Pequeño nódulo de 3 mm en el lumen bronquiolar en el segmento anterior del lóbulo superior derecho, posiblemente corresponda a impactación mucosa. Nódulo parcialmente calcificado a 6 mm en el segmento basal posterior del lóbulo inferior derecho, posiblemente residual. Mínimo enfisema pulmonar. Retículo subpleural bilateral de predominio basal. No se observa panal. Grandes vasos mediastínicos permeables y de calibre conservado. Escasas placas de ateroma parietales aórticas. Corazón de tamaño normal. No se observa derrame pericárdico. No se identifica adenopatías. Esqueleto torácico sin lesiones destructivas. Secuelas de fracturas costales posteriores bilaterales.
Impresión diagnóstica: Sin evidencias de diseminación secundaria. Enfermedad pulmonar intersticial difusa leve.